TC de tórax
Descripción de hallazgos: Examen técnicamente adecuado, con buena opacificación de la arteria pulmonar y sus ramas. Extensos defectos de llene centrales en ambas ramas principales de la arteria pulmonar. A derecha se extiende a todas las ramas lobares, todas las segmentarias del lóbulo superior, y segmentaria basal posterior del lóbulo inferior. A izquierda se extiende a la rama para segmento anterior del lóbulo superior, ramas en el segmento superior del lóbulo inferior y segmentaria basal proximales lateral y posterior. Cámaras cardiacas de tamaño conservado, con relación VD/VI < 1. Sin derrame pericárdico significativo. Tronco de la arteria pulmonar de 27 mm de diámetro. Leve dilatación de la aorta ascendente de 40 mm. Ateromatosis parcialmente calcificada de la aorta y vasos supraaórticos No se observan linfonodos mediastínicos aumentados de tamaño. No identifico derrame pleural ni neumotórax. Tráquea y bronquios principales permeables. Pulmones poco insuflados, sin imágenes de condensación ni nódulos sospechosos. Esqueleto torácico sin lesiones de aspecto agresivo.
Impresión: Extenso tromboembolismo pulmonar agudo bilateral multisegmentario, sin signos de sobrecarga ventricular derecha. Leve dilatación de aorta torácica. Ateromatosis parcialmente calcificada aortoiliaca.